Descripción de hallazgos: Vía área principal permeable con secreción intratraqueal en pared posterior a nivel cervical. Pulmones sin imágenes de condensación o nódulos sospechosos. Superficies pleurales y pericardio sin alteraciones. Corazón de tamaño normal. Grandes vasos mediastínicos de calibre y trayecto normales. El tronco de la arteria pulmonar mide 23 mm y la aorta ascendente mide 30 mm. No se observan linfonodos mediastínicos mayores a 10 mm. Esqueleto toracico sin lesiones destructivas.
Impresión diagnóstica: Examen sin hallazgos sugerentes de diseminación de su enfermedad en el tórax.